Informe de TC de tórax
Descripción de hallazgos: Árbol traqueo-bronquial principal permeable. Pulmones adecuadamente insuflados, sin imágenes de condensación. No han aparecido nódulos de aspecto sospechoso. Nódulos subpleurales poligonales menores de 4 mm en LM y língula, con aspecto de linfonodos intrapulmonares. Superficies pleurales y pericardio sin alteraciones. Corazón de tamaño normal. Grandes vasos mediastínicos de trayecto y calibre normales. No se observan linfonodos mediastínicos aumentados de tamaño. Esófago-entero anastomosis ascendida al tórax, amplia y sin masas adyacentes. Esqueleto torácico sin lesiones de aspecto agresivo. Reservorio de quimioterapia subcutáneo pectoral derecho con extremo de catéter en vena cava superior.
Impresión: Sin evidencia de diseminación torácica.